TC de tórax
Hallazgos: Árbol tráqueo-bronquial principal permeable. Grandes vasos mediastínicos de trayecto y calibre normal. Pequeña placa calcificada marginal del arco aórtico. Tronco de la arteria pulmonar de 22mm de diámetro. Pulmones sin imágenes de condensación ni nódulos mayores a 3mm. Atelectasia parcial anteromedial basal izquierda de morfología discoide. No se observa derrame pleural. No se observa linfonodos mediastínicos aumentados de tamaño. Corazón de tamaño normal. Pequeño nódulo suprarrenal izquierdo de 14 mm. Quiste renal derecho. No se observan lesiones óseas infiltrativas.
Impresión: Estudio pulmonar sin hallazgos significativos. Pequeño nódulo suprarrenal izquierdo, posiblemente un adenoma.